TOMOGRAFÍA COMPUTADA DE TÓRAX
ANTECEDENTES CLÍNICOS: Shock séptico sin foco. Shock séptico de foco pulmonar. THO. Comparación: Tomografía computada de 29 de agosto de 2019.
HALLAZGOS: Tráquea: Cánula traqueal bien situada. Parénquima: Disminución de los focos de relleno alveolar. Opacidades lineales atelectásicas y leve aumento atenuación en vidrio esmerilado. Pleura: Resolución casi completa del derrame pleural derecho. Aorta torácica y arteria pulmonar de calibre conservado. Vía venosa en vena cava superior. Corazón: Normal. Linfonodos mediastínicos: normales. Esófago. Sonda enteral. Estructura ósea fractura bilaterales sin cambios. Partes blandas de la pared: Sin hallazgos.
IMPRESIÓN: Disminución de los focos de relleno alveolar bilateral. Disminución del derrame pleural derecho.